Informe de TC de tórax
Hallazgos: Árbol tráqueo-bronquial principal permeable. Pulmones sin imágenes de condensación ni nódulos sospechosos. Superficies pleurales y pericardio sin alteraciones. Corazón de tamaño normal. Grandes vasos mediastínicos de calibre y trayecto normal. No se observa adenopatías mediastínicas. Esqueleto torácico sin lesiones traumáticas ni infiltrativas.
Impresión: Examen sin hallazgos patológicos.